DESCRIPCIÓN DE HALLAZGOS: Árbol traqueo-bronquial permeable. No se observa focos de condensación. Nódulos de 3 mm en segmento apical de lóbulo superior derecho (imágenes 67, 46, 63). Nódulo de 6 mm (imagen 156) en segmento medial de lóbulo medio. Nódulo en vidrio esmerilado de 6 mm en el segmento anterior del lóbulo superior izquierdo (imagen 61). Banda atelectásica en LM y otras basales izquierdas. No se observa derrame pleural ni pericárdico. Corazón de tamaño aumentado. Grandes vasos supraaórticos de configuración normal. Aorta y coronarias con placas parietales calcificadas. No se observa linfonodos mayores a 10 mm. Cambios degenerativos en columna dorsal. Lesiones líticas en cuerpos vertebrales de T9, T10 y L1, mal delimitadas. Pequeño nódulo tiroideo derecho calcificado.
IMPRESIÓN: Nódulos pulmonares bilaterales, inespecíficos. Atelectasia parcial del lóbulo medio. Lesiones líticas en cuerpos vertebrales de T9, T10 y L1, de aspecto agresivo.